Informe de TC de tórax

Hallazgos:
Traquea y bronquios fuentes permeables, con tubo endotraqueal a aproximadamente 30 mm de la carina. Condensación y atelectasia de los lóbulos inferiores, y segmentos posteriores de lóbulos superiores, que ha aumentado respecto al estudio previo, especialmente a derecha. Algunos focos de relleno alveolar peribronco vasculares en el lóbulo medio. Leve derrame pleural bilateral a izquierda se instalo drenaje percutaneo y el derrame disminuyó, a derecha ha aumentado. No se observa neumotórax. Grandes vasos mediastínicos de calibre conservado. Corazón de tamaño normal. Linfonodos mediastínicos de tamaño normal. Catéter venoso yugular derecho con extremo insinuado en aurícula derecha. Sonda enteral con extremo infradiafragmático.

Impresión diagnóstica:
Condensación y atelectasia de los lóbulos inferiores y parte de los lóbulos superiores, de mayor cuantía que en estudio previo. Leve derrame pleural bilateral.